DESCRIPCIÓN DE HALLAZGOS:
Cánula de traqueostomía a 50 mm de la carina. Árbol traqueo-bronquial principal permeable, con escasas secreciones mucosas en tráquea y en bronquio lobar inferior derecho. En control actual el árbol bronquial del lóbulo inferior derecho también se observa permeable. Leve disminución de tamaño del área de consolidación del lóbulo inferior derecho, persistiendo las zonas de licuefacción y cavitaciones en su espesor. Los restantes pequeños focos de relleno alveolar del lóbulo superior derecho no han variado significativamente en tamaño ni tampoco se han agregado nuevos focos. Disminución de tamaño de nódulo subpleural sólido del lóbulo medio, que mide 6 mm (antes 10 mm), sin signos de cavitación actual. (Imagen 193). Significativa resolución de las atelectasia del segmento basal posterior del lóbulo inferior izquierdo. Persisten algunas finas bandas atelectásicas bibasales. Ya se observa derrame pleural. No se identifica derrame ni pericárdico. Diminución de tamaño de las adenopatías subcarinal de 15 mm (antes 20 mm) e hiliar derecha de 14 mm (antes 15 mm). Resto del estudio sin cambios significativos.

IMPRESIÓN:
Control de neumonía necrotizante del lóbulo inferior derecho, la cual muestra leve disminución de tamaño. Pequeños focos de condensación en el lóbulo superior derecho, sin variación significativa. Adenopatías subcarinales e hiliares derechas de menor tamaño. Disminución de las atelectasias basales izquierdas y resolución del derrame pleural.